Tomografía computada de tórax
Descripción de hallazgos: Vía aérea principal permeable, con impactación mucosa no obstructiva en el segmento basal posterior del LII. Disminución del volumen del LSD, con reemplazo de su parénquima por bronquiectasias saculares, asociado a hiperinsuflación compensatoria principalmente del LID, sin cambios significativos. Atelectasias subsegmentarias en los segmentos medial y basal anterior con escasas bronquiolectasias por tracción, asociado a finas bandas parenquimatosas en los segmentos basales posterior y lateral del LII de discreta mayor cuantía. No se observa imágenes de condensación ni nódulos mayores de 5 mm. Superficies pleurales y pericardio sin alteraciones. Corazón de tamaño normal. Aorta ascendente levemente aumentada de calibre, mide 41 mm. Aumento de calibre del tronco de la arteria pulmonar, mide hasta 35 mm. No se identifican linfonodos mediastínicos ni axilares aumentados de tamaño. No se observan lesiones óseas traumáticas ni destructivas.
Impresión diagnóstica: Atelectasia y bronquiectasias del LSD, de aspecto secuelar, sin variación significativa. Leve dilatación aórtica. Dilatación de la arteria pulmonar que puede estar en contexto hipertensión pulmonar.